Tomografía computada de tórax
Hallazgos: Árbol tráqueo-bronquial principal permeable. Grandes vasos mediastínicos de trayecto y calibre normal. Tronco arteria pulmonar 24mm, aorta ascendente 30 mm y descendente 24 mm. Se observa derrame pleural derecho leve con condensación atelectásica parcial del lóbulo inferior derecho. Nódulos en la cisura mayor derecha y nódulos en la pleura parietal. Se observan algunas opacidades nodulares bilaterales. Nódulos pulmonares No se observa linfonodos mediastínicos aumentados de tamaño. Corazón de tamaño normal.
Impresión diagnóstica: Derrame pleural derecho asociado a nódulos pleurales sospechoso de una enfermedad pleural metastásica. Condensación atelectásica parcial del lóbulo inferior derecho.